Informe de TC de tórax
Antecedentes clínicos: Dolor abdominal estudio.
Hallazgos: Tráquea y bronquios permeables. Moderado derrame pleural bilateral sin signos de organización, asociado a atelectasia pasiva en las regiones basales y posteriores de los lóbulos inferiores. Leve vidrio esmerilado adyacente a la atelectasia descrita. No se observan focos de hipoperfusión del parénquima. No se identifican nódulos sospechosos. Vía venosa en vena cava superior. Arteria pulmonar de calibre conservado. Defecto de leve en arteria para el segmento medial del lóbulo medio. Corazón de tamaño normal. Aorta torácica de trayecto y calibre conservado. Leve cantidad de líquido pericárdico. Sonda enteral avanzada al abdomen. No se observan adenopatías hiliares o mediastínicas. Estructura ósea sin lesiones destructivas o infiltrativas.
Impresión diagnóstica: Hallazgos compatibles con tromboembolismo pulmonar segmentario Derrame pleural moderado. Atelectasia secundaria en los lóbulos inferiores. Opacidades en vidrio esmerilado en los lóbulos inferiores, posiblemente de origen inflamatorio.